Informe de TC de tórax

Hallazgos:
Árbol traqueo-bronquial principal permeable, con engrosamiento bronquial difuso. Focos de condensación peribroncovasculares en segmento medial del lóbulo medio y nódulos centrolobulillares, algunos con morfología de “árbol en brote” en segmento superior del lóbulo inferior derecho. Superficie pleural y pericardio sin alteraciones. Corazón de tamaño normal. Calcificaciones coronarias. Leve cantidad de líquido pericárdico. Grandes vasos mediastínicos de trayecto y calibre normal. El tronco de la arteria pulmonar mide 25 mm. Calcificaciones de la raíz aórtica. No se observa adenopatías. No se observa lesiones óseas de aspecto destructivo. Secuelas de fracturas antiguas de 5°, 8° y 9° arcos costales derechos.

Impresión:
Estudio sin evidencia de diseminación torácica. Focos de condensación y nódulos centrolobulillares pulmonares derechos, sugerentes de proceso inflamatorio - infeccioso. Ateromatosis aortocoronaria.